TC de tórax

Hallazgos:
Árbol traqueo-bronquial principal permeable. Severo derrame pleural izquierdo, con densidad cercana al agua y sin signos de loculación, que determina atelectasia casi completa del pulmón ipsilateral y desviación de las estructuras de la línea media hacia la derecha. Derrame pleural laminar derecho. No se observa nódulos sospechosos. Pericardio sin alteraciones. Corazón de tamaño normal. Grandes vasos mediastínicos de trayecto y calibre normales. Disminución difusa de la densidad del pool sanguíneo sugerente de anemia. No se observan linfonodos mediastínicos aumentados de tamaño. Esqueleto torácico sin lesiones infiltrativas evidentes.

Impresión:
Severo derrame pleural izquierdo. Derrame pleural laminar derecho.